Tomografía computada de tórax
Descripción de hallazgos: Tráquea y bronquios principales permeables. Se identifican condensaciones y opacidades parcheadas en vidrio esmerilado y engrosamiento septal en lóbulos superiores. Enfisema centrolobulillar de predominio en lóbulos superiores. Se mantiene importante disminución de volumen del lóbulo inferior izquierdo, con condensación de segmentos basales. Persiste engrosamiento de hojas pleurales izquierdas con algunas imágenes densas adosadas a la superficie pleural y leve derrame pleural izquierdo. Aneurisma sacular de la aorta a nivel del istmo sin variación. Ateromatosis calcica de aorta torácica y arterias coronarias. Corazón de tamaño normal.
Impresión diagnóstica: Condensaciones parcheadas en lobulos superiores que pudieran ser origen infeccioso. Se sugiere controlar. Resto del examen sin variaciones significativos.